DESCRIPCIÓN DE HALLAZGOS:
Árbol tráqueo-bronquial principal permeable. Grandes vasos mediastínicos de trayecto y calibre normal. Pequeña bula subpleural apical derecha de 7 mm. No se reconoce enfisema pulmonar. Neumotórax laminar derecho. Atelectasias basales subsegmentarias bilaterales. No se observa linfonodos mediastínicos aumentados de tamaño. Corazón de tamaño normal. Moderado enfisema de partes blandas en hemitórax derecho. Tubo pleural con extremo distal en ápice derecho.

IMPRESIÓN:
Neumotórax laminar derecho. Pequeña bula subpleural apical. Atelectasias bibasales. Enfisema de partes blandas moderado.